Descripción de hallazgos: Vía aérea principal permeable. No se observa imágenes de condensación. Bandas atelectásicas en lóbulos inferiores. Nódulos no mayores de 2 mm en el segmento posterior del lóbulo superior derecho y basal lateral del lóbulo inferior izquierdo, ambos sin variaciones. No se observa derrame pleural ni neumotórax. Grandes vasos mediastínicos de trayecto conservados. Dilatación focal del arco aórtico con diámetro de 40 mm, sin cambios al comparar con examen previo. Placas de ateroma calcificadas parietales aórticas. Corazón de tamaño normal. Calcificaciones en arterias coronarias. No se observa linfonodos mediastínicos mayores de 10 mm. Fracturas costales antiguas izquierdas consolidadas.
Impresión: Examen sin cambios al comparar con estudio anterior. Dilatación focal en el arco aórtico. Ateromatosis cálcica aórtica y de arterias coronarias.